TC de tórax

Hallazgos:
Árbol traqueo-bronquial principal permeable. Cambios cicatriciales pleuro-pulmonares apicales a derecha. Bronquios de paredes engrosadas. Bronquiectasias en lóbulo medio, con fenómenos de impactación mucosa distal. Nódulos centrolobulillares pequeños en el lóbulo medio. Tenue retículo subpleural lateral, sin gradiente significativa, con aisladas bronquiolectasias por tracción en la base izquierda. No se observa panal. Mínimo enfisema paraseptal. Nódulo sólido de 7 mm en el segmento medial del lóbulo medio. Resto de nódulos no superan los 3 mm. Atelectasias subsegmentarias bibasales, en língula y lóbulo medio. Superficies pleurales y pericardio sin alteraciones. Corazón de tamaño normal. Placas calcificadas en las arterias coronarias. Grandes vasos mediastínicos de trayecto y calibre normales. Extensas placas ateromatosas calcificadas en aorta, ramas supraaórticas y aorta abdominal. En la aorta abdominal se identifica aneurisma infrarrenal de aproximadamente 31 mm de diámetro en su porción visible. No se observan linfonodos mediastínicos aumentados de tamaño. Acuñamiento del cuerpo vertebral de L3, anterolistesis y disminución de altura del cuerpo vertebral de C7. Resto del esqueleto torácico sin lesiones traumáticas ni infiltrativas evidentes. Hernia hiatal por deslizamiento. Quiste hepático en segmento VII. Vía biliar extrahepática dilatada hasta 9 mm. Lesión quística pancreática en el cuerpo, de 8 mm. Divertículo duodenal y divertículos de colon.

Impresión diagnóstica:
Bronquiectasias y algunos signos inflamatorios de la vía aérea pequeña en el lóbulo medio. Signos de fibrosis pulmonar leve. Mínimo enfisema pulmonar. Nódulo sólido en el lóbulo medio, de naturaleza indeterminada. Ateromatosis aortocoronaria. Aneurisma de aorta infrarrenal. Acuñamiento del cuerpo vertebral de L3, anterolistesis y disminución de altura del cuerpo vertebral de C7. Hernia hiatal por deslizamiento.